Descripción de hallazgos:
Vía aérea principal permeable. Pequeños traqueoceles posterolaterales derechos. No se observa focos de condensación. Áreas de vidrio esmerilado bilaterales en el segmento posterior del LSD y en el segmento superior del LII, asociado a nódulos centrolobulilares en configuración en árbol en brote en los segmentos basales medial y posterior del lóbulo inferior derecho. Engrosamiento bronquial del lóbulo superior derecho. Pequeños nódulos pulmonares bilaterales, el mayor de ellos en el segmento laterobasal derecho mide 4 mm. Persisten las bandas atelectásicas en língula y lóbulo medio. Pequeño quiste pulmonar de 11 mm en el LSI. No se observa derrame pleural. Grandes vasos mediastínicos de calibre y trayecto normales. Placas de ateroma calcificado aorto-coronarias. Corazón de tamaño normal. No se observan linfonodos mediastínicos mayores de 10 mm. Esqueleto torácico sin lesiones de aspecto agresivo. Quiste renal izquierdo de 30 mm.

Impresión diagnóstica:
Vidrio esmerilado bilateral con nódulos centrolobulillares en el LID posiblemente de origen infeccioso. Nódulos pulmonares bilaterales, de naturaleza indeterminada, sin cambios respecto al examen previo. Ateromatosis aorto-coronaria. Quiste renal izquierdo.